TC de tórax

Hallazgos:
Árbol traqueo-bronquial principal permeable. Extenso derrame pleural derecho, que se extiende hasta los lóbulos superiores, asociado a engrosamiento y realce pleural. Este determina atelectasia del lóbulo inferior, medio y parcial del lóbulo superior. No se identifican imágenes de condensación ni nódulos sospechosos Corazón de tamaño normal. Pericardio sin alteraciones. Grandes vasos mediastínicos de trayecto y calibre normales. Escasas placas ateromatosas calcificadas en el arco aórtico y aorta descendente. Múltiples adenopatías cervicales bajas, paratraqueales, subcarinales, hiliares, crurales y paracardiacas, de hasta 10 mm en su eje menor. Esqueleto torácico sin lesiones traumáticas ni infiltrativas evidentes. Lesiones nodulares hipodensas en el segmento VII hepático de hasta 8 mm. Calcificaciones en la glándula suprarrenal derecha.

Impresión:
Extenso derrame pleural derecho asociado engrosamiento y realce pleural compatible con derrame pleural complicado. Considerar empiema según cuadro clínico del paciente. Múltiples adenopatías mediastínicas. Nódulos hipodensos hepáticos, indeterminados. Ateromatosis aórtica.